TOMOGRAFÍA COMPUTADA DE TÓRAX

HALLAZGOS:
Tráquea y bronquios fuentes permeables. Pulmones bien insuflados. Persisten sin variación nódulos pulmonares en regiones apicales de ambos pulmones y el segmento superior del lóbulo inferior sin variaciones significativas con respecto a estudio previo. La configuración de éstos es compatible con broncoceles. Los mayores miden hasta 24 mm, algunos de ellos calcificados. Existen algunas bronquiectasias por tracción en segmento apical del lóbulo superior derecho, posiblemente cicatricial. Existe atelectasia del segmento posterior del lóbulo superior derecho, con algunas bronquiectasias por tracción. No se observan nódulos cavitados ni árbol en brote. Linfonodos mediastínicos no aumentados de tamaño. Grandes vasos mediastínicos de calibre y trayecto conservado. Corazón de tamaño conservado. En cortes abdominales altos destaca la presencia de quistes renales derechos.

IMPRESIÓN:
Control de TBC pulmonar sin signos de actividad actual. Broncoceles en ambos lobulos superiores y segmento superior del lobulo inferior derecho posiblemente secundarios a estenosis bronquial cicatricial.